TOMOGRAFÍA COMPUTADA DE TÓRAX
HALLAZGOS: Examen limitado por artefactos de movimiento en las bases pulmonares. Se obtiene contraste adecuado de la arteria pulmonar y sus ramas. No se observa defectos de llene sugerentes de trombo hasta ramas segmentarias. Tronco de la arteria pulmonar discretamente dilatado. Cámaras ventriculares cardiacas de tamaño normal. Relación VD/VI menor a 1. Crecimiento biauricular con predominio de aurícula izquierda. Árbol traqueo bronquial principal permeable. Abundantes secreciones adheridas a las paredes traqueales y de bronquios principales. Tapon mucoso en el bronquio lobar inferior izquierdo. Abundantes placas calcificadas en las paredes aórticas y en arterias coronarias. Patrón de atenuación en mosaico de perfusión en ambos pulmones, posiblemente por patología de la vía aérea pequeña. Nódulo poligonal de aspecto cicactricial en el vértice del LSI de 9 mm de diámetro. Escasas imágenes de bronquiolectasias por tracción en la periferia de ambos pulmones, lo que sugiere fibrosis. Derrame pleural laminar a derecha. No se observa linfonodos mediastínicos aumentados de tamaño.
IMPRESIÓN: Examen sin evidencias de tromboembolía pulmonar hasta ramas segmentarias. Enfermedad pulmonar difusa con patron en mosaico y escasas imágenes de fibrosis cortical ¿neumonitis por hipersensibilidad crónica? Ateromatosis calcica aórtica y coronaria. Cardiomegalia a expensas de ambas aurículas.